Tomografía computada de tórax

Hallazgos:
Árbol traqueo-bronquial principal permeable. No se observan focos de condensación ni nódulos pulmonares sospechosos mayores de 3 mm. Fina banda atelectásica subsegmentaria basal anteromedial del LII, sin cambios. Superficies pleurales y pericardio sin alteraciones. Corazón de tamaño normal. Grandes vasos mediastínicos de trayecto y calibre normales. No se observa linfonodos mediastínicos ni hiliares aumentados de tamaño. Esqueleto torácico sin lesiones de carácter agresivo. Reservorio de quimioterapia en región pectoral derecha con extremo distal del catéter en vena cava superior. Pequeña hernia hiatal.

Impresión:
Estudio torácico sin signos de diseminación de primario conocido.